Tomografía computada de tórax
Hallazgos: Árbol tráqueo bronquial principal permeable. No se observa la condensación del lóbulo superior derecho. El nódulo lobulado del lóbulo medio, no presenta cambios respecto a examen previo. Pequeñas bandas atelectasicas bibasales de aspecto subsegmentario. Superficies pleurales y pericardio sin alteraciones. Corazón de tamaño normal. El tronco de la arteria pulmonar mide 22 mm, la aorta ascendente 30 mm y la aorta descendente 22 mm. Calcificaciones parietales en el arco aórtico y en arterias coronarias. Hernias diafragmáticas posteriores de Bochdalek en ambos campos pulmonares. No se observa linfonodos mediastínicos aumentados de tamaño. No hay otros hallazgos significativos para consignar en comparación con examen previo.
Impresión: Regresión de la condensación del lóbulo superior derecho. Ateromatosis aórtica y coronaria. Nódulo pulmonar derecho sin cambios. Hernias diafragmáticas bilaterales.